Informe de TC de tórax

Descripción de hallazgos:
Tráquea y bronquios fuentes permeables. Engrosamiento difuso de las paredes bronquiales, especialmente la del bronquio para el lóbulo medio, que presenta leve disminución de calibre. Fenómenos de impactación mucosa de la vía aérea distal. No se observa focos de condensación. Bandas atelectásicas en lóbulos inferiores. Enfisema pulmonar centrolobulillar bilateral. Banda densa pulmonar apical derecha con pequeñas calcificaciones, con a leve retracción del parénquima adyacente, de aspecto residual. En relación a ella se observa imagen nodular de 5 mm de diámetro, de contorno irregular, Pequeños nódulos pulmonares bilaterales menores de 4 mm. No se observa derrame pleural. Grandes vasos mediastínicos de trayecto normal, con placas de ateroma parcialmente calcificadas parietales aórticas y en troncos supraaórticos. Corazón de tamaño normal. Calcificaciones en arterias coronarias. No se observa linfonodos mediastínicos aumentados de tamaño. Pequeña hernia hiatal por deslizamiento. Nódulos hipodensos tiroideos bilaterales. Pequeña hernia diafragmática posterior derecha con contenido adiposo. Calcificación periférica cortical renal derecha. Dilatación de la pelvis renal e imágenes hipodensas posiblemente quísticas en riñón izquierdo.

Impresión diagnóstica:
Signos de enfermedad de la vía aérea. Enfisema pulmonar. Banda cicatricial del lóbulo superior derecho asociada a pequeña imagen nodular. Se sugiere controlar. Ateromatosis cálcica aórtica, de troncos supraaórticos y arterias coronarias.